TC DE TÓRAX
HALLAZGOS: Examen con artefactos respiratorios. Alambres de esternotomía continuos. Clips mediastínicos. Árbol traqueo-bronquial principal permeable. Pulmones adecuadamente insuflados, no observo focos de condensación, ni nódulos pulmonares mayores a 4 mm. Algunas calcificaciones pleurales parietal y en cisura mayor de pulmón derecho, concordante con pleurodesis. No se observa derrame pleural. Adherencia pleural en pulmón izquierdo. Superficie pericárdica sin alteraciones, sin derrame pericárdico. Corazón de tamaño normal. Prótesis valvular tricuspídea. En la región apical de ventrículo derecho se observa imagen ovalada subendocardica hipodensa de 28 mm de diámetro mayor, que compromete músculos papilares del aparato sub valvular tricuspídeo. No observo linfonodos mediastínicos aumentados de tamaño. No se observan lesiones óseas traumáticas ni infiltrativas.
IMPRESIÓN: Nódulo hipodenso en el interior del ventrículo derecho concordante con masa residual de primario conocido. No observo signos de progresión local ni diseminación a distancia en el tórax.